Tomografía computada de tórax
Hallazgos: Tráquea y bronquios principales permeables. Linfonodos hiliares bilaterales, los mayores de aproximadamente 12 mm en el eje menor. Provocan discreta disminución de calibre de los bronquios lobares inferiores y del bronquio del LM.. Nódulo densamente calcificado de 12 mm de diámetro en el lóbulo medio. Nódulo sub sólido de 7 mm de diámetro en el segmento apicoposterior de LSI (imagen 74). Pequeño nódulo yuxta frénico de 5 mm de diámetro en el LII. Finas bandas atelectásicas en el LM y lóbulos inferiores Imágenes aisladas de enfisema en los lóbulos superiores. Cámaras cardíacas de tamaño dentro de rangos normales. Derrame pericárdico laminar. Calcificaciones en territorio de arterias coronarias. Grandes vasos mediastínicos trayecto y calibre normales. Placas calcificadas en las paredes aórticas. Discreto pectus excavatum.
Impresión: Ateromatosis cálcica aórtica y coronaria. Adenopatías hiliares bilaterales con discreta disminución de calibre de bronquios lobares inferiores y LM. Nódulo subsólido del LII de naturaleza indeterminada. Nódulo calcificado de aspecto benigno en el LSD. Derrame pericárdico laminar.